Hallazgos:
Árbol traqueo-bronquial principal permeable. HA regresado casi completamente el compromiso pulmonar visible en estudio de febrero, sólo se observan escasas opacidades en vidrio esmerilado inespecíficas en las regiones superiores. No se observan nódulos mayores de 3 mm. Superficies pleurales y pericardio sin alteraciones. Corazón de tamaño normal. Grandes vasos mediastínicos de trayecto y calibre normales. El tronco de la arteria pulmonar mide 25mm Linfonodos mediastínicos aumentados de tamaño, en particular uno adyacente a la aorta descendente que mide 14 mm y está de mayor tamaño que en el estudio anterior. Esqueleto torácico sin lesiones. Ganglio axilar izquierdo calcificado.

Impresión:
Regresión del compromiso pulmonar visible en estudio anterior. Adenopatías mediastrínicas.